TOMOGRAFÍA COMPUTADA DE TÓRAX
HALLAZGOS: Árbol traqueo bronquial principal permeable. Cambios postquirúrgicos de resección de nódulos del segmento apico posterior del lóbulo superior izquierdo, con elementos de sutura a este nivel. Las bandas lineales de aspecto cicatricial del segmento anterior del lóbulo superior derecho y en el segmento superior del lóbulo inferior derecho permanecen estables. En el segmento anterior del lóbulo superior izquierdo se ha hecho evidente un pequeño nódulo irregular de 4 mm con una calcificación nodular en su interior. Adyacente a este en el borde mediastínico se observa una pequeña área irregular, densa, con un área tenuemente calcificada. Estos nódulos eran pequeñas imágenes cálcicas en el estudio anterior y medían no mas de 2 mm El nódulo del segmento basal lateral del lóbulo inferior derecho permanece estable, actualmente mide 4 mm. No se observan imágenes de condensación, derrame pleural ni neumotórax. Grandes vasos mediastínicos de trayecto y calibre normal. La aorta ascendente mide 30 mm y el tronco de la arteria pulmonar mide 29 mm Corazón de tamaño normal. No se observan linfonodos mediastínicos aumentados de tamaño. Gran hernia hiatal con ascenso de colon transverso, cuerpo pancreático y gran parte del estómago. Esqueleto sin lesiones óseas destructivas.
IMPRESIÓN: Nódulos pulmonares izquierdos parcialmente calificados que impresionan lesiones secundarias. Cambios post quirúrgicos bilaterales. Gran hernia diafragmática con contenido gástrico, colónico y pancreático sin signos de complicación.